INFORME DE TC DE TÓRAX
HALLAZGOS: Se obtiene adecuada opacificación de la arteria pulmonar y de sus ramas principales, no identificando defectos de llene del árbol arterial pulmonar compatibles con trombos. Tronco de la arteria pulmonar de calibre normal, mide 24 mm. Corazón de tamaño normal, con adecuada relación VD/VI. Pericardio fino, sin derrame. No se observa derrame pleural. Atelectasia parcial del lóbulo superior derecho asociado a bronquiectasias por tracción y diminución de volumen, de aspecto cicatricial. Finas bandas atelectásicas en lóbulo medio. Tenues opacidades y retículo subpleural en el aspecto anterior del lóbulo superior derecho y lóbulo medio, posiblemente post actínicas. No se identifican focos de condensación. Pequeño opacidad nodular adosada a un vaso y aplanada en el lóbulo superior izquierdo de 6 mm, con aspecto de un linfonodo intrapulmonar. Vía aérea central principal permeable. No se identifican adenopatías mediastínicas ni en cadenas mamarias internas. Cambios post mastectomía y vaciamiento ganglionar axilar derecho. Reservorio de quimioterapia en región pectoral izquierda, con extremo distal del catéter insinuado en la aurícula derecha. Pequeña hernia hiatal por deslizamiento. Aneurisma calcificado de la arteria esplénica.
IMPRESIÓN: Estudio negativo para tromboembolismo pulmonar. Cambios post actínicos, con atelectasia cicatricial y bronquiectasias en el lóbulo superior derecho. Hernia hiatal.